DESCRIPCIÓN DE HALLAZGOS: Adecuado opacificación de arterias pulmonares, sin imágenes sugerentes de tromboembolismo. Árbol tráqueo-bronquial principal permeable. Pulmones bien insuflados, sin sombras de condensación ni nódulos. Focos de enfsema centroacinoso bilateral. No se observa derrame pleural ni neumotorax. Grandes vasos mediastínicos de trayecto y calibre normal. Se observan placas de ateroma calcificadas a nivel aórtico y coronario y calficiaciones a nivel de anillo valvular aórtico y mitral. No se observa linfonodos mediastínicos aumentados de tamaño. Corazón de tamaño normal.
IMPRESIÓN DIAGNÓSTICA: Examen sin hallazgos sugerentes de tromboembolismo pulmonar. Ateromatosis calcica coronaria y aórtica. Signos de valvulopatía aórtica y mitral